TOMOGRAFÍA COMPUTADA DE TÓRAX

DESCRIPCIÓN DE HALLAZGOS:
Traquea y bronquios principales permeables. Engrosamiento difuso de las paredes bronquiales. Opacidades en árbol en brote, agrupadas, en segmentos basales del lóbulo inferior derecho. No observo focos de consolidación en parénquima pulmonar. No hay evidencias de derrame pleural ni derrame pericárdico. Adenopatías mediastínicas paratraqueales inferiores, subcarinales, con diámetros de hasta 10 mm. Adenopatías confluentes en ambas regiones axilares. Reservorio de quimioterapia en pared torácica en pared torácica superior derecho, con extremo distal de catéter a nivel de vena cava superior.

IMPRESIÓN:
Adenopatías axilares bilaterales. Adenopatías mediastínicas. Alteración difusa de la vía aérea de aspecto inflamatorio, foco de bronquiolitis lóbulo inferior derecho.